INFORME DE TC DE TÓRAX
DESCRIPCIÓN DE HALLAZGOS: Tráquea y bronquios principales permeables y de calibre normal. En el parénquima pulmonar no se observan focos de condensación ni nódulos. Opacidad lineal en el hemitórax derecho de aspecto residual. Disminución de volumen del segmento medial del lóbulo medio. Opacidad lineal en la língula, también de aspecto residual. Superficies pleurales normales, sin derrame ni neumotórax. Grandes vasos de configuración conservada. La aorta ascendente mide 3 cm y la aorta descendente 2,5 cm, esta última afinándose hacia distal. No hay evidencias de disección ni dilatación. Arteria pulmonar de calibre normal. No se observan imágenes de tromboembolismo. No se observan linfonodos hiliares o mediastínicos aumentados de tamaño. Esófago de grosor y calibre normal.
IMPRESIÓN: Opacidades lineales de aspecto residual en ambos pulmones. No se observan signos de dilatación o síndrome aórtico agudo.